Hallazgos: Se ha retirado unos de los drenajes pleurales izquierdos. Tubo endotraqueal con extremo distal a 5 cms de la carina. Linea venosa con su extremo distal en vena cava superior. Sonda de alimentación enteral con extremo distal en estómago. Condensación del lóbulo inferior izquierdo, con algunas imagenes redondeadas hipodensas en su espesor sugerentes de pequeños abscesos, sin cambios significiativos respecto a examen previo. Pequeña condensación en el segmento lingular inferior, también con centro hipodenso, sin cambios respecto a examen previo. Derrame pleural derecho de moderada cuantía, con fenómenos de atelectasia pasiva en el parénquima adyacente. Derrame pleural izquierdo loculado, con algunas burbujas aéreas en su interior, de mayor cuantía respecto a examen previo. Neumotórax izquierdo, de mayor cuantía respecto a examen previo. Defecto de llene a nivel de las ramas del segmento posterior y anterior del lóbulo superior derecho. Tronco de la arteria pulmonar de calibre normal, mide hasta 22 mm. Cámaras cardiacas de tamaño normal. Relación VD/VI menor a 1.No se identifica derrame pericárdico. Adenopatías paratraqueales subcarinales y en ventana aorto pulmonar, de hasta 14 mm. Líquido periesplénico y perihepático, sin cambios. En el polo superior del bazo se aprecia una zona hipodensa periférica correspondiente a pseudoaneurisma descrito previamente Nódulo tiroideo de 5 mm a nivel del istmo.
Impresión: Focos de condensación pulmonares izquierdos con imágenes sugerentes de abscedación, sin cambios. Defectos de llene en las ramas posterior y anterior del lóbulo superior derecho, compatible con tromboembolismo. Se sugiere complementar con AngioTC. Derrame pleural izquierdo, de mayor cuantía respecto a examen previo. Neumotórax izquierdo, de mayor cuantía respecto a examen previo. Resto del examen sin cambios.